TC de tórax
Descripción de hallazgos: Árbol traqueobronquial principal permeable. No se observan focos de condensación ni nódulos sospechosos. Densidades lineales y bronquiectasias cilíndricas en lóbulo superior derecho de aspecto residual. Leve irregularidad del plano de la pleura a nivel del seno costofrénico derecho que pudiera ser de origen residual, se sugiere controlar. Pericardio sin alteraciones. Corazón de tamaño normal. Defecto de llene central en la vena yugular interna izquierda con aspecto de artefacto de flujo. Resto de grandes vasos de trayecto y calibre normales. Calcificación de arterias coronarias. Linfonodos mediastínicos de tamaño normal. Esqueleto torácico sin lesiones traumáticas ni destructivas.
Impresión diagnóstica: Examen sin signos de diseminación intratorácica.